TC DE TÓRAX
HALLAZGOS: Tráquea y bronquios principales permeables. Numerosos focos de atenuación en vidrio esmerilado comprometiendo todo los lóbulos pulmonares. En los lóbulos inferiores se suman foco de condensación. No se observa linfonodos mediastínicos aumentados de tamaño. Grandes vasos mediastínicos de trayecto y calibre normales. Escasas placas calcificadas en las paredes aórticas y vasos supraaórticos. No se observa derrame pleural. Colelitiasis.
IMPRESIÓN: Hallazgos compatibles con neumonía multifocal, compatible con covid 19.